Tomografía computada de tórax

Hallazgos:
Tráquea y bronquios principales permeables, de calibre conservado. Campos pulmonares sin imágenes de condensación. Nódulos pulmonares menores a 5 mm, algunos subpleurales y otros centrolobulillares, de predominio en lóbulos superiores. Actualmente, no se observa los nódulos cavitados previamente descritos. No se observa derrame pleural. Corazón de tamaño normal, sin derrame pericárdico. Grandes vasos mediastínicos de calibre y trayecto conservado. Linfonodos supraclaviculares y mediastínicos paratraqueales superiores e inferiores bilaterales, paraaórticos, prevasculares menores de 10 mm. Linfonodo de 14 mm de diámetro menor a nivel subaórtico. Aumento de tamaño del lóbulo tiroideo izquierdo y calcificaciones tiroideas bilaterales de hasta 10 mm. Esqueleto óseo torácico sin lesiones destructivas.

Impresión:
Patrón nodular pulmonar bilateral. Entre los diagnósticos diferenciales considerar histiocitosis de células de Langerhans (hábito tabáquico suspendido y nódulos cavitados en regresión). Linfonodos mediastínicos levemente aumentados de tamaño. Bocio nodular.